TC DE TÓRAX

HALLAZGOS:
Se logra adecuado contraste a nivel de arteria pulmonar y ramas segmentarias. No se observan defectos de llene sugerentes de trombos. Arteria pulmonar a nivel de la bifurcación de calibre normal, mide 2,4 cm. Cámaras cardiacas de tamaño normal, sin desviación de septo y con relación VD/VI menor a 1. Árbol tráqueo-bronquial principal permeable. Grandes vasos mediastínicos de trayecto y calibre normal. Pulmones bien insuflados, sin imágenes de condensación. Tres pequeños nodulos pulmonares calcificados en pulmon izquierdo, segmento apicoposterior, basal medial y posterior menores de 4 mm. Otros pequeños nodulos pleurales en base derecha. No se observa derrame pleural. No se observa linfonodos mediastínicos aumentados de tamaño. Valvula protesica en valvula aortica. Algunos fenomenos hipoventilatorios bibasales. Alambres de cerclaje esternal.

IMPRESIÓN DIAGNÓSTICA:
Examen sin evidencias de tromboembolismo pulmonar.